TC de tórax
Hallazgos: Los pequeños nódulos pulmonares visualizados en estudio previo no presentan cambios de morfología ni tamaño. Uno de los nódulos que se observa en el lóbulo inferior izquierdo ya no se observa. No han aparecido otros nódulos. No se observa focos de condensación. Grandes vasos de configuración y calibre normal. Corazón de tamaño conservado. No se observan linfonodos hiliares o mediastínicos aumentados de tamaño.
Impresión: Control de pequeños nódulos pulmonares y cambios significativos al comparar con estudio anterior. Uno de ellos ya no es visible.